Hallazgos:
Examen técnicamente adecuado, con buena opacificación de la arteria pulmonar y sus ramas. No se observan defectos de llene en el árbol arterial pulmonar compatibles con trombos. Tronco de la arteria pulmonar de 26 mm de diámetro. Cámaras cardiacas aumentadas de tamaño, con relación VD/VI < 1. Grandes vasos mediastínicos sin alteraciones. No se observan linfonodos mediastínicos aumentados de tamaño. Árbol traqueo-bronquial principal permeable. Leve derrame pleural bilateral, condensación atelectásica bibasal. Catéter venoso central que ingresa por vena yugular derecha, con extremo distal en vena cava superior.

Impresión:
Examen sin evidencias de tromboembolismo pulmonar. Leve derrame pleural bilateral. Condensación atelectásica bibasal. Cardiomegalia.